TOMOGRAFÍA COMPUTADA DE TÓRAX
DESCRIPCIÓN DE HALLAZGOS: Arbol traqueobronquial principal permeable. No se observan imágenes de condensación ni nódulos pulmonares. No se observa derrame pleural ni neumotórax. Aorta ascendente, mide 25 mm. El tronco de la arteria pulmonar mide 22 mm. Linfonodos mediastínicos de tamaño normal. Linfonodos axilares derechos aumentados de tamaño, el mayor mide 22 mm de diámetro menor. Corazón de tamaño normal. No se observa derrame pericárdico.
IMPRESIÓN DIAGNÓSTICA: Linfoadenopatías axilares derechas.